Hallazgos:
Han disminuido las opacidades en vidrio esmerilado peribroncovasculares y de configuración en árbol en brote que comprometían el lóbulo superior derecho y lóbulo medio, sin embargo, han aparecido numerosas opacidades centrolobulillares de similares características y algo confluentes en ambos lóbulos inferiores, siendo mayores en segmentos basales posteriores. Vía aérea principal permeable. Enfisema pulmonar sin cambios. Nódulos sólidos y subsólidos de hasta 4 mm sin cambios. Superficies pleurales y pericardio sin alteraciones. Corazón de tamaño normal. Grandes vasos mediastínicos de calibre normal, permeables Linfonodos mediastínicos sin cambios. Esqueleto torácico sin lesiones destructivas. Esófago torácico con sonda enteral avanzada al abdomen.

Impresión:
Numerosos nódulos centrolobulillares bilaterales, que han aumentado en ambos lóbulos inferiores e impresionan corresponder a focos de bronquiolitis infecciosa multifocal. En este control además se observa disminución del compromiso en lóbulos superiores y lóbulo medio. Resto sin nuevos hallazgos.